TC de tórax

Hallazgos:
Tráquea y bronquios principales permeables. En el segmento basal posterior del lóbulo inferior izquierdo persiste una opacidad nodular de aproximadamente 9 mm, sin cambios (imagen 141). En el lóbulo inferior derecho persiste un nódulo cavitado de 8 mm (imagen 101). En el segmento ápico-posterior del lóbulo superior izquierdo ha disminuido de tamaño un nódulo subpleural, medía 6 y actualmente mide 5 mm (imagen 43), en el segmento anterior del lóbulo superior derecho se identifica uno de los pequeños nódulos descritos en estudio previo, que mide 4 mm (imagen 65), sin cambios. No se observa adenopatías mediastínicas. Corazón y grandes vasos de calibre y trayecto normal. No hay derrame pleural ni pericárdico. Reservorio de quimioterapia en pared torácica superior izquierda con extremo distal de catéter en tronco venoso izquierdo, el cual se ve de escaso calibre.

Impresión diagnóstica:
Nódulos pulmonares, los que han permanecido en general estables al comparar con estudio previo, incluso un nódulo cavitado del lóbulo inferior derecho.